Tomografía computada de tórax

Hallazgos:
Árbol tráqueo bronquial principal permeable. Pulmones bien insuflados, no se observan signos de condensación ni nódulos mayores de 3 mm. Corazón de tamaño normal con algunas calcificaciones de la válvula aórtica, sin derrame pericárdico. Tronco de la arteria pulmonar mide 29 mm., vasos mediastínicos de trayecto y calibre normal con algunas calcificaciones parietales aórticas aisladas. No se observa derrame pleural. Algunos micronódulos pleurales basales posteriores bilaterales. Marcada disminución de tamaño de adenopatías cervicales y mediastínicas vistos en examen previo, incluyendo la de mayor tamaño subcarinal, que actualmente mide 20 mm. y medía 28 mm en el mismo eje. También han disminuido de tamaño las adenopatías axilares. Sin lesiones óseas traumáticas ni destructivas. Espondilosis dorsal.

Impresión:
Disminución de adenopatías cervicales, axilares y mediastínicas.